TC de tórax

Hallazgos:
Tráquea y bronquios fuentes permeables. Leve dilatación bronquial cilíndrica bilateral. Persisten estables los nódulos peribroncovasculares de 5 mm del segmento superior del lóbulo inferior derecho (174) y del segmento basal anteromedial del lóbulo inferior izquierdo (194). No han aparecido nuevos nódulos. Enfisema paraseptal leve. Se mantiene estable la atelectasia redonda basal posterior del lóbulo inferior a izquierda. No se identifica foco de condensación ni derrame pleural. Corazón tamaño normal. Sin derrame pericárdico. Cambios postquirúrgicos de reemplazo valvular aórtico y de aorta ascendente. Arterias coronarias reimplantadas en aorta ascendente. No se observa cambios significativos en el flap de disección aórtico con extensión a tronco braquicefálico (en éste con trombosis del falso lumen), a arteria subclavia izquierda y a aorta descendente abdominal. Diámetro máximo aórtico de 42 mm en aorta descendente proximal. Colaterales venosas en el mediastino. No se observan adenopatías mediastínicas. No han aparecido lesiones óseas destructivas en el esqueleto torácico. Reservorio de quimioterapia en región pectoral derecha con extremo distal en la vena cava superior Alambres de esternotomía continuos. Pequeña hernia hiatal por deslizamiento.

Impresión diagnóstica:
Control de cáncer colorrectal con pequeños nódulos pulmonares sin cambios. Resto del estudio sin variaciones significativas.